TOMOGRAFÍA COMPUTADA DE TÓRAX

DESCRIPCIÓN DE HALLAZGOS:
Aorta torácica de calibre y trayecto conservados en todos sus segmentos. No se observan dilataciones, hematomas intramurales ni flaps de disección. Discreta ateromatosis mixta del arco aórtico. Tronco de la aorta pulmonar mide 27 mm de diámetro. No se observan signos de tromboembolismo. Corazón de tamaño normal. Pericardio sin alteraciones. No se observan linfonodos mediastínicos aumentados de tamaño. Vía aérea principal permeable. En el segmento apical de lóbulo superior derecho, en su aspecto medial, a la altura de los cuerpos vertebrales de T2 a T4, se observa masa polilobulada de ubicación paravertebral, que mide 22 x 48 x 48 mm en sus ejes transverso, anteroposterior y cefalocaudal respectivamente, la cual sobrepasa la pleura mediastínica y contacta la pared lateral derecha del esófago. Adyacente y superior a esta masa se observa bula de 35 mm con área de vidrio esmerilado periférico. Enfisema paraseptal substancial. Cicatrices lineales con material de sutura en el segmento apical del lóbulo superior derecho, adyacente a la masa ya descrita, y otra en la periferia del lóbulo inferior derecho. No se observa derrame pleural. Esqueleto torácico sin lesiones destructivas.

IMPRESIÓN DIAGNÓSTICA:
Masa periférica en segmento apical del lóbulo superior derecho, de ubicación paravertebral, con signos de compromiso de tejido adiposo mediastínico y en contacto con el esófago, plantea neoplasia broncogénica como primera posibilidad. Enfisema pulmonar moderado. Leve ateromatosis aórtica.